TC de tórax
Descripción de hallazgos: Examen limitado por escasa insuflación. No se observan defectos de llene en el árbol arterial pulmonar compatible con trombos. El tronco de la arteria pulmonar mide 28 mm de diámetro. Las cámaras cardíacas son de tamaño conservado con una relación VD/VI menor a uno. Grandes vasos mediastínicos de calibre normal. Ateromatosis aórtica con una placa en el cayado que tiene un trombo adherido que se proyecta al lúmen, de 11 mm. Linfonodos hiliares bilaterales y subcarinales aumentados de tamaño de hasta 12 mm a nivel subcarinal. Lipomatosis mediastínica. Arbol traqueo-bronquial principal permeable. Opacidades reticulares bilaterales de distribución periférica mayor hacia ambas bases, asociado a algunas bronquiolectasias basales y dudoso opacidades en vidrio esmerilado parcheado. No se observa fenómenos de panalización. Banda atelectasia subsegmentaria de aspecto residual apical derecha. No se observan nódulos pulmonares mayores a 3 mm. No se observa derrame pleural. Placas pleurales calcificadas pequeñas, bilaterales, algunas de ellas ubicadas en la pleura en relación a la superficie del diafragma. Esqueleto torácico sin evidencias de lesiones destructivas.
Impresión: Examen sin evidencias de tromboembolismo pulmonar. Signos de enfermedad pleural relacionada al asbesto. El compromiso pulmonar intersticial visualizado puede corresponder a una manifestación de asbestosis. Adenopatías mediastínicas e hiliares aisladas. Ateromatosis aórtica. Trombo parietal en el cayado aórtico.